INFORME DE TC DE TÓRAX
HALLAZGOS: Árbol traqueo-bronquial principal de calibre conservado. Pequeño traqueoceles. No se identifican imágenes de condensación. Múltiples nódulos pulmonares bilaterales de distribución al azar, con algunos nódulos de mayor tamaño de contornos irregulares e incluso espiculados. A modo de ejemplo los de mayor tamaño y espiculados de 11 mm en lóbulo superior derecho (imagen 125) y otro paracisural en lóbulo medio de 13 mm (imagen 192). Engrosamiento pleural nodular e irregular en la región apical derecha, que determina retracción parenquimatosa. Leve enfisema paraseptal y centroacinar de predominio en lóbulos superiores. Derrame pleural bilateral moderada cuantía, algo mayor a izquierda y que determina atelectasia de algunos segmentos basales bilaterales en ambos lóbulos inferiores. Corazón de tamaño normal. Ateromatosis de vasos coronarios. Grandes vasos mediastínicos de calibre conservado. Placas ateromatosas parcialmente calcificadas en aorta y vasos supraaórticos. Adenopatías retrocrurales bilaterales mayores a derecha de hasta 23 mm. Linfonodos mediastínicos menores de 10mm. Adenopatía hiliar derecha de 10 mm. Múltiples lesiones líticas en cuerpos vertebrales y arcos costales sexto y noveno izquierdos Glándula tiroides aumentada levemente de tamaño, con nódulo hipodenso de 9 mm a izquierda.
IMPRESIÓN: Nódulos pulmonares bilaterales, compatible con implantes secundarios. Engrosamiento pleural apical derecho y múltiples lesiones líticas en esqueleto torácico, posiblemente por compromiso secundario. Leve enfisema pulmonar. Ateromatosis aortocoronaria y de vasos supraaórticos. Adenopatías retrocrurales e hiliar derecha. Bocio nodular